TC de tórax

Hallazgos:
Leve artefacto de movimiento respiratorio. Adecuado contraste de arteria pulmonar y ramas principales. No se observan defectos de llene sugerentes de trombos. Tronco de la arteria pulmonar de calibre normal. Corazón de tamaño conservado, con un relación VD-VI menor a 1. Aorta torácica de calibre conservado. Linfonodos mediastínicos de tamaño normal. Vía aérea principal permeable. No se observan focos de condensación. No se observa derrame pleural. Nódulo hipodenso de 4 mm en lóbulo tiroideo derecho.

Impresión:
Examen sin evidencias de tromboembolismo pulmonar.